Descripción de hallazgos:
Árbol traqueobronquial principal permeable, con impactaciones mucosas en los segmentos anterior del lóbulo superior derecho, medial del lóbulo medio y lingular. Pequeño foco de condensación subpleural en el segmento anterior del lóbulo superior izquierdo, sin variaciones significativas. Engrosamiento septal, bandas parenquimatosas retráctiles bibasales y tenue opacidad en vidrio esmerilado mayor a izquierda, de similares características que en examen previo. No han aparecido nuevos focos de condensación ni nódulos sospechosos. No se observa derrame pleural Corazón de tamaño normal. Mínimo derrame pericárdico, sin cambios. Grandes vasos mediastínicos de trayecto y calibre conservados. Menor calibre de un corto segmento de la vena yugular interna derecha, como secuela de trombosis, sin cambios. Linfonodos mediastínicos sin variaciones significativas, no mayores de 10 mm. Nódulo sólido mamario derecho pequeño sin cambios. No han aparecido nuevas lesiones óseas escleróticas. Resto de las lesiones óseas sin cambios significativos. Reservorio de quimioterapia pectoral derecho con extremo distal de catéter en vena cava superior.

Impresión:
Control de cáncer gástrico sin variaciones significativas respecto a estudio previo.